Hallazgos: Árbol traqueo-bronquial principal permeable. Pulmones adecuadamente insuflados. No se observa foco de condensación. Nódulo pulmonar sólido de 2mm en el segmento apicoposterior del LSI (imagen 43), sin cambios. No han aparecido otros nódulos pulmonares. Superficies pleurales y pericardio sin alteraciones. Corazón de tamaño normal. Grandes vasos mediastínicos de trayecto y calibre normales. Reservorio de quimioterapia con extremo distal en la vena cava superior. Leve disminución de tamaño de adenopatía infiltrativa para aórtica izquierda. Actualmente mide 14 mm de espesor (en estudio previo 15mm). Pequeñas adenopatías paraesofágicas inferiores derechas, sin cambios significativos. Esqueleto torácico sin lesiones traumáticas ni infiltrativas. El esófago persiste con engrosamiento parietal concéntrico en su tercio distal, con extensión a la unión gastroesofágica y curvatura menor del estómago.
Impresión: Persiste engrosamiento parietal del esófago distal, con extensión a la unión gastro esofágica. Adenopatía para aórtica de leve menor tamaño. Aumento de tamaño de adenopatías paraesofágicas. Nódulo pulmonar sin cambios.